Tomografía computada de tórax

Hallazgos:
Tráquea y bronquios: permeables, sin alteraciones. Parénquima: En expiración, se observa atenuación en mosaico bilateral. No se observan focos de condensación. Bandas atelectásicas a nivel de la língula y del segmento antero-medial del lóbulo inferior izquierdo. Pleura: normal. Vasos mediastínicos: el tronco de la arteria pulmonar mide 26 mm. Ateromatosis aórtica calcificada a nivel del arco aórtico, aorta torácica y aorta abdominal. Las placas de la aorta descendente y abdominal gruesa, de morfología irregular, una de ellas ulcerada. Dilatación leve de la aorta descendente en el tercio medio donde alcanza 25 mm. En la región proximal, mide 24 mm. Corazón de tamaño normal. Aneurisma del septo interauricular. Esófago: normal. Ganglios mediastínicos: de tamaño normal. Estructura ósea: Espondilosis dorsal. Foco de enostosis en el cuerpo vertebral de T10. Pared torácica: sin alteraciones.

Impresión diagnóstica:
Finas bandas atelectásicas en la língula y lóbulo inferior izquierdo. Enfermedad ateromatosa mixta de la aorta. Leve dilatación de aorta descendente.